Informe de TC de tórax

Hallazgos:
Árbol tráqueo-bronquial principal permeable. Grandes vasos mediastínicos de trayecto y calibre normal. Foco de condensación con broncograma aéreo en el segmento superior del lobulo inferior izquierdo, sin imágenes de cavitacion. No se observa derrame pleural. No se observa linfonodos mediastínicos aumentados de tamaño. Corazón de tamaño normal.

Impresión:
Imagen compatible con neumonia del lobulo inferior izquierdo.